Descripción de hallazgos:
Ha disminuido la extensión del vidrio esmerilado visible previamente, y algunas áreas han evolucionado hacia condensación, aunque de menor extensión, opacidades lineales irregulares y dilatación bronquiolar. No se han agregado otras alteraciones en el parénquima, en particular focos de condensación o vidrio esmerilado en zonas distintas a las descritas y visibles previamente. No hay nódulos pulmonares. Escasas imágenes de enfisema. No se observa derrame pleural. Grandes vasos sin cambios. Corazón

Impresión:
Alteración difusa de la estructura ósea y fracturas vertebrales en el contexto de su patología de base.